TC DE TÓRAX

HALLAZGOS:
Vía aérea central permeable. Parénquima pulmonar parcialmente insuflado. Nódulo sólido de 7 mm en lóbulo inferior derecho (imagen 157). Nódulo de 5 mm en lóbulo inferior izquierdo (imagen 127). Nódulo de 4 mm en lóbulo superior izquierdo (imagen 56). Corazón y vasos mediastínicos de calibre y trayecto normales, no se demostró adenopatías en mediastino. No hay derrame pleural ni pericárdico. En el esqueleto torácico no se demostró lesiones destructivas.

IMPRESIÓN DIAGNÓSTICA:
Nódulos pulmonares, en el contexto sugerentes de implantes.